Tomografía computada de tórax
Antecedentes: Neutropenia febril.
Hallazgos: Vía aérea permeable. Parénquima sin focos de condensación o nódulos mayores de 5 mm. No se observa derrame pleural. Aorta y arteria pulmonar de calibre conservado. Corazón de tamaño normal. Linfonodos mediastínicos e hiliares de tamaño normal. Pequeño nódulo tiroideo derecho de 8 mm. Estructura ósea sin lesiones.
Impresión diagnóstica: Sin hallazgos de un compromiso infeccioso en el tórax.